Tomografía computada de tórax

Hallazgos:
Retracción del lobulo inferior derecho por cambios post-quirurgicos Ha desaparecido nódulo solido descrito en el segmento apical del LSD por resolución quirúrgica (Segmectectomía) Han desaparecido los tres nódulos solidos descritos en el segmento superior del LID por resolución quirúrgica. (segmectectmía). Se observan cambios post-quirurgicos en los segmentos descritos. Se observa un nódulo sólido subpleural de hasta 4 mm (imagen 60) en el segmento anteromedial del lóbulo inferior izquierdo, ya visualizado en examen previo, sin cambios significativos Nódulo sólido de 5 mm y otro de 6 mm en el lóbulo inferior izquierdo (imagen 73 y 68). Ambos han aumentado discretamente de tamaño. Las restantes lesiones no presentan cambios significativos. Arbol traqueo-bronquial principal permeable Corazón de tamaño normal. Pericardio fino. No se observa linfonodos mediastínicos aumentados de tamaño No se observa derrame pleural. Esqueleto toracico sin lesiones

Impresión:
Nódulo sólido subpleural izquierdo sin cambios significativos. Discreto aumento de tamaño de dos nódulos pulmonares del lóbulo inferior derecho.